DESCRIPCIÓN DE HALLAZGOS:
Examen técnicamente adecuado, con buena opacificación de la arteria pulmonar y sus ramas. No se observan defectos de llene en el árbol arterial pulmonar compatibles con trombos. Tronco de la arteria pulmonar de 30 mm de diámetro. Cámaras cardiacas de tamaño conservado, con relación VD/VI < 1. Grandes vasos mediastínicos sin alteraciones. Como variante anatómica se identifica origen común de la carótida común derecha y tronco arterial braquiocefálico. Linfonodo prevascular de 11 mm de diámetro menor. No se aprecian otras adenopatías mediastínicas ni hiliares. Superficies pleurales y pericardio sin alteraciones. Árbol traqueo-bronquial principal permeable. Pulmones adecuadamente insuflados, sin imágenes de condensación ni nódulos sospechosos. Esqueleto torácico sin lesiones traumáticas ni infiltrativas evidentes. Nódulo tiroideo derecho de 7 mm.

IMPRESIÓN DIAGNÓSTICA:
Examen sin evidencias de tromboembolismo pulmonar. Adenopatía prevascular. Nódulo tiroideo derecho.